HALLAZGOS: Árbol traqueo-bronquial principal permeable. Pequeñas atelectasias bibasales subsegmentarias, sin imágenes de condensación ni nódulos sospechosos. Superficies pleurales y pericardio sin alteraciones. Corazón de tamaño normal. Grandes vasos mediastínicos de trayecto y calibre normales. Discreta ateromatosis cálcica aortocoronaria y en subclavia derecha. No se observa linfonodos mediastínicos aumentados de tamaño. Esqueleto torácico muestra una fractura reciente de la sexta costilla derecha, a nivel anterolateral, sin desplazamiento significativo. Incidentalmente se aprecia clips metálicos en relación al fondo gástrico.
IMPRESIÓN: Fractura reciente de la sexta costilla derecha. Ateromatosis aortocoronaria.